TC de tórax

Descripción de hallazgos:
Traquea y bronquios principales permeables. Campos pulmonares bien expandidos. Nódulos pulmonares bilaterales menores de 10 mm, sin cambios. No hay condensaciones. No hay signos de enfermedad de vía aérea pequeña. No se observa derrame pleural. Corazón de tamaño normal. No hay derrame pericardico. Adenopatía de la cadena mamaria interna derecha, linfonodos aumentados de tamaño prevasculares y paratraqueales superiores y adenopatias paracardiacas se mantiene de similares características.